TC de tórax

Descripción de hallazgos:
Árbol traqueo-bronquial principal permeable. Examen limitado por artefacto de movimiento respiratorio, lo que dificulta la evaluación del parénquima pulmonar No se observa focos de condensación. Opacidades reticulares de distribución periférica bilateral, asociado a mínimas bronquiolectasias por tracción. No se observa panal. Derrame pleural derecho, laminar. Leve derrame pericárdico. Corazón de tamaño normal. Grandes vasos mediastínicos de trayecto y calibre normales. Ateromatosis cálcica de la aorta, arterias coronarias y troncos supraaórticos. No se observa linfonodos mediastínicos aumentados de tamaño. Esqueleto torácico sin lesiones traumáticas ni destructivas. Hernia hiatal por deslizamiento.

Impresión:
Signos de enfermedad pulmonar intersticial, con elementos de fibrosis. Derrame pleural derecho, laminar. Leve derrame pericárdico. Ateromatosis aortocoronaria y de troncos supraaórticos. Hernia hiatal.